Hallazgos: Arbol traqueobronquial principal permeable. Densidades reticulares intralobulillares de distribución preferentemente cortical y hacia las bases pulmonares asociada a algunas áreas de atenuación en vidrio esmerilado y escasas por tracción. También se observa algunos septos engrosados. No se observa panal. Nódulo poligonal de 6 mm de diámetro en el lóbulo medio periférico. Linfonodos mediastínicos paratraqueales discretamente aumentados de tamaño. Abundantes placas calcificadas en las paredes aórticas. Dilatación del tronco de la arteria pulmonar (3,4 cm). No se observa derrame pleural. Acentuada espondilosis dorsal. Colección líquida de pared bien definida en la región axilar izquierda, de aproximadamente 9 cm de diámetro en el eje mayor. Edema en el tejido mamario izquierdo. Nódulo paracisural de 6 mm de diámetro en el segmento superior del lóbulo inferior izquierdo.
Impresión: Enfermedad pulmonar difusa cuyas características son compatibles con NSIP. Nódulo poligonal de aspecto benigno (posiblemente linfonodo intrapulmonar en el lóbulo medio). Colección líquida axilar izquierda. Nódulo adosado a la cisura de aspecto benigno en el segmento superior del lóbulo inferior izquierdo.